TC DE TÓRAX
DESCRIPCIÓN DE HALLAZGOS: Tráquea y bronquios principales permeables. Algunas bronquiectasias cilíndricas en lóbulo medio y lóbulo inferior derecho y bronquiectasias predominantemente quísticas en el lóbulo inferior izquierdo, mayores en la región central. Destaca la presencia de contenido nodular hipodenso en las bronquiectasias quísticas mediales del lóbulo inferior izquierdo, de aproximadamente 13 mm en su eje mayor en el plano axial. No identifico focos de condensación. Nódulo pulmonar sólido de 4 mm en segmento apical del lóbulo superior derecho (imagen 57). no se observa nódulos de morfología sospechosa. No se observa derrame pleural. Pequeños engrosamientos pleuroparenquimatosos en los lóbulos superiores, inespecíficos. Grandes vasos mediastínicos de calibre conservado. Placas ateromatosas cálcicas de troncos supraaórticos y aorta. Tronco de la arteria pulmonar mide 28 mm. No se identifica adenopatías mediastínicas ni hiliares. Pequeño linfonodo del nivel segmentario del lóbulo inferior izquierdo de 6 mm. Corazón de tamaño normal. No se visualiza derrame pericárdico. Nódulos hipodensos tiroideos de hasta 7 mm. Esqueleto óseo sin lesiones de aspecto agresivo. Cambios degenerativos multisegmentarios vertebrales, con incurvación escoliótica de columna dorsal superior de convexidad derecha. Imagen hipodensa en el segmento hepático II de 26 mm, de aspecto quístico simple. Pequeña hernia hiatal por deslizamiento. Calcificación puntiforme mamaria izquierda.
IMPRESIÓN: Bronquiectasias bilaterales, con contenido nodular en el lóbulo inferior izquierdo, que puede corresponder a ocupación mucosa o a infección fúngica (micetoma). Ateromatosis aórtica y de troncos supraaórticos. Nódulos tiroideos. Pequeña hernia hiatal.